TC de tórax

Descripción de hallazgos:
Examen técnicamente adecuado, con buena opacificación de la arteria pulmonar y sus ramas. Defectos de llene intraluminales en las ramas segmentarias del lóbulo medio y del segmento posterior del LSD, compatibles con trombos, los que predominan hacia el aspecto marginal de la pared de los vasos y de la bifurcación de las ramas segmentarias, con algunos septos lineales, lo que sugiere una trombosis no reciente. Tronco de la arteria pulmonar de 27mm de diámetro. Aumento de tamaño del ventrículo izquierdo, con relación VD/VI < 1. Grandes vasos mediastínicos sin alteraciones. No se observan linfonodos mediastínicos aumentados de tamaño. No se observa derrame pleural ni pericárdico. Árbol traqueo-bronquial principal permeable. Pulmones adecuadamente insuflados, sin imágenes de condensación ni nódulos sospechosos. Banda atelectásica en el lóbulo medio. Esqueleto torácico sin lesiones.

Impresión diagnóstica:
Signos de tromboembolismo pulmonar segmentario derecho, de aspecto no reciente. Banda atelectásica en el lóbulo medio.